Descripción de hallazgos: Marcapaso en pared torácica superior izquierda con electrodos a nivel de la orijuela, y ventrículo derecho, este último con su extremo distal a nivel del apex, donde sobrepasa el plano miocárdico en aproximadamente 2 mm, a este nivel no se verifica presencia de hematoma, alteración de la densidad de la grasa ni derrame pericárdico regional. Aorta torácica de calibre normal. Arteria pulmonar de calibre conservado. Calcificaciones en arterias coronarias. Tráquea y bronquios principales permeables, no hay focos de condensación, atelectasia ni derrame pleural.
Impresión: Control de implante de marcapaso en que se verifica que electrodo de ventrículo derecho protruye aproximadamente 2 mm del miocardio, sin evidencias de hematoma, ni derrame pericardicos asociados.